Descripción de hallazgos:
Se logra adecuado contraste a nivel de arteria pulmonar y ramas segmentarias. Defecto de llene periférico compatible con trombo a nivel de la rama segmentaria anterior del LSD. También se identifica un pequeño defecto de llene central en la rama posterior del LID. Defecto de llene de la arteria del lóbulo inferior izquierda, con extensión a sus ramas segmentarias, la cuál se observa disminuida de calibre. Arteria pulmonar a nivel de la bifurcación mide 34mm. Dilatación de las arterias bronquiales, miden hasta 3 mm. Corazón de tamaño normal. Relación VD/VI es menor a 1. Árbol tráqueo-bronquial principal permeable. Aorta torácica y ramas supraaórticas de trayecto y calibre normal. Dilatación de las arterias bronquiales, miden hasta 3 mm. No se observa linfonodos mediastínicos aumentados de tamaño. Pequeñas condensaciones subsegmentarias periféricas en base pulmonar izquierda. No se observa derrame pleural.

Impresión diagnóstica:
Tromboembolismo pulmonar crónico de la rama anterior del lóbulo superior derecho y de la arteria del lóbulo inferior izquierda, asociado a signos de hipertensión pulmonar. Tromboembolismo pulmonar de aspecto agudo de la rama posterior del lóbulo inferior derecho. Pequeños focos de condensación subsegmentaria periférica basal izquierda, sin cambios respecto a examen previo.